TC de tórax

Hallazgos:
Examen técnicamente adecuado, con buena opacificación de la arteria pulmonar y sus ramas. Defectos de llene lineales en la zona de bifurcación de los segmentos basales anterior y medial del LID y en la bifurcación del segmento apical del LSD, sin dilatación de los vasos comprometidos. Dilatación del tronco de la arteria pulmonar de 32 mm de diámetro, de menor cuantía que en examen previo, medía 34 mm. Cámaras cardiacas de tamaño conservado, con relación VD/VI >1. Resto de grandes vasos mediastínicos sin alteraciones. No se observan linfonodos mediastínicos aumentados de tamaño. Nódulo sólido en mediastino anterior de 16 mm, sin cambios respecto a examen previo. Superficies pleurales y pericardio sin alteraciones. Árbol traqueo-bronquial principal permeable. Pulmones adecuadamente insuflados, sin imágenes de condensación ni nódulos sospechosos. Esqueleto torácico sin lesiones traumáticas ni infiltrativas evidentes. Gran hernia hiatal por deslizamiento con la totalidad del estómago intratorácico, el que se encuentra volvulado en el eje organoaxial. Aumento de tamaño de la glándula tiroides, con nódulos bilaterales.

Impresión diagnóstica:
Tromboembolismo pulmonar multisegmentario derecho, de aspecto no reciente. Aumento de calibre de la arteria pulmonar y crecimiento de cámaras derechas, que puede traducir hipertensión pulmonar. Nódulo sólido mediastínico anterior, que puede corresponder a timoma o adenopatía, estable en tamaño. Gran hernia hiatal. Bocio nodular.